Descripción de hallazgos:
Árbol traqueo-bronquial principal permeable. Escasas secreciones traqueales. No se identifican imágenes de condensación. Nódulo pulmonar sólido de 6 mm en lóbulo superior derecho (imagen 120). Escasas opacidades reticulares subpleurales en el aspecto posteromedial de ambos lóbulos inferiores, inespecíficas. Superficies pleurales y pericardio sin alteraciones. Grandes vasos mediastínicos de calibre y trayecto conservados. Calcificaciones aórticas y en vasos supraaórticos. Corazón de tamaño normal. Tenues calcificaciones en vasos coronarios. Cambios degenerativos en columna dorsal y fracturas con aplastamiento de cuerpos vertebrales de T7 y L2. Glándula tiroides de aspecto levemente heterogénea. Algunos linfonodos cervicales bajos parcialmente calcificados.

Impresión diagnóstica:
Pequeño nódulo pulmonar derecho de naturaleza indeterminada. Ateromatosis aortocoronaria y de vasos supraaórticos. Glándula tiroides de aspecto levemente heterogéneo, puede ser mejor caracterizada con ecografía. Fracturas de cuerpos vertebrales.